INFORME DE TC DE TÓRAX
HALLAZGOS: Vía aérea principal permeable. No se observan focos de condensación. Engrosamiento del intersticio axial y septal bilateral, mayor a derecha. Ascenso del hemidiafragma derecho y fenómenos atelectásicos en los lóbulos inferiores. Tenues opacidades en vidrio esmerilado, peribronco vasculares de predominio central. Derrame pleural bilateral laminar. No se observa neumotórax. Grandes vasos mediastínicos de trayecto conservado, con extensas calcificaciones parietales aórticas y en tronco supraaórticos. Calcificación en el lúmen de la vena cava superior, tronco braquicefálico derecho y disminución de calibre de la vena innominada, con mayor probabilidad por secuelas de trombosis previa. El tronco de la arteria pulmonar mide aproximadamente 32 mm. Corazón de tamaño algo aumentado, con extensas calcificaciones en planos valvulares aórticos mitral y de arterias coronarias. Linfonodos mediastínicos de tamaño normal.
IMPRESIÓN DIAGNÓSTICA: Cardiomegalia. Signos de edema intersticial pulmonar bilateral. Valvulopatía aórtica y posiblemente mitral. Leve dilatación del tronco de la arteria pulmonar. Derrame pleural laminar bilateral. Ateromatosis cálcica aórtica, de tronco supraaórticos y de arterias coronarias.